Informe de TC de tórax

Descripción de hallazgos:
Examen técnicamente adecuado, con buena opacificación de la arteria pulmonar y sus ramas. Defectos de llene en central que forman ángulos agudos con la pared en las ramas arteriales para los segmentos basal posterior y lateral del lóbulo inferior derecho. Tronco de la arteria pulmonar de 37 mm de diámetro. Cámaras cardiacas de tamaño conservado, con relación VD/VI < 1. Ateromatosis aórtica parcialmente calcificada. No se observan linfonodos mediastínicos aumentados de tamaño. Derrame pleural leve izquierda, asociado a atelectasia del segmento posterolateral del lóbulo inferior izquierdo. Árbol traqueo-bronquial principal permeable. No se observan focos de condensación ni nódulos sospechosos. Pequeños nódulos centrolobulillares mal delimitados en ambos campos pulmonares. Esqueleto torácico sin lesiones destructivas.

Impresión:
Tromboembolismo pulmonar de ramas segmentarias para lóbulo inferior derecho de aspecto agudo, sin signos de sobrecarga del VD. Aumento de calibre del tronco arteria pulmonar y pequeños nódulos centrolobulillares bilaterales, que impresiona estar en contexto de hipertensión pulmonar. Derrame pleural leve a izquierda, con atelectasia pasiva parcial del lóbulo inferior. Ateromatosis aórtica.